Hallazgos:
Tráquea y bronquios principales permeables. Pulmones poco insuflados con gruesas bandas atelectásicas en ambas bases pulmonares. En los parénquimas pulmonares no observo nódulos sospechosos, hay una serie de opacidades nodulares agrupadas en el segmento ápico posterior del lóbulo superior izquierdo, que son sugerentes de bronquiolitis. Corazón y vasos del mediastino de calibre y trayecto normales. Linfonodo mediastínico previo-vascular , de 6 mm. de diámetro menor. Calcificaciones del botón aórtico y ateromatosis de la aorta descendente.

Impresión:
Bandas atelectásicas en bases pulmonares. Ateromatosis cálcica de la aorta torácica. Opacidades nodulares agrupadas de lóbulo superior izquierdo, sugerentes de bronquiolitis, eventualmente controlar.